Tomografía computada de tórax

Hallazgos:
Tubo traqueal bien posicionado. Los bronquios principales se ven permeables, pero hay contenido mucoso ocupando parcialmente el lumen del izquierdo, y oclusión por material hipodenso en bronquio interlobar izquierdo, con atelectasia lobar distal, sugerente de un tapón mucoso. Opacidades en vidrio esmerilado parcheadas en lóbulo superior e inferior derechos de predominio en segmentos posteriores. Atelectasias planas en ambas bases pulmonares. En mediastino la aorta y la arteria pulmonar son de calibre normal, existen linfonodos aumentados de tamaño en ubicación paratraqueal inferior y subcarinal. Derrame pericárdico laminar. No observo derrame pleural. No observo neumotórax ni neumomediastino. Los cortes que incluyen abdomen muestran sobredistensión de la cámara gástrica. En los segmentos visibles del cuello se ve una adenopatía paraesofágica derecha de aproximadamente 15 mm, y aumento de tamaño de la glándula tiroides, además de algunas burbujas subcutáneas.

Impresión diagnóstica:
Tapón mucoso bronquio interlobar izquierdo con atelectasia lobar secundaria. Opacidades de relleno alveolar parcial a derecha que pueden tener relación con fenómenos de aspiración. Sobredistensión de la cámara gástrica. Adenopatía cervical baja derecha, enfisema de partes blandas cérvico-torácica.